Informe de TC de tórax

Descripción de hallazgos:
Árbol tráqueo-bronquial principal permeable. Grandes vasos mediastínicos de trayecto y calibre normales. Pulmones bien insuflados, sin imágenes de condensación. Opacidad poligonal en segmento anterior de lóbulo superior izquierdo. Focos bilaterales de opacidades en vidrio esmerilado centrolobulillares en lóbulos superiores. Bronquiectasias cilíndricas, retículo centrolobulillar y escasa panalizacion bibasal. Nòdulos menores a 5 mm de naturaleza indeterminada en segmentos apical de lóbulo superior y lateral de lóbulo medio derechos. No se observa derrame pleural. No se observa linfonodos mediastínicos aumentados de tamaño. Corazón de tamaño normal.

Impresión diagnóstica:
Enfermedad pulmonar difusa con elementos de fibrosis, de patrón no característico de UIP